TC de tórax
Descripción de hallazgos: Tráquea y bronquios principales permeables. Lobectomía inferior izquierda, sin proliferación en torno al muñón. Estructuras vasculares mediastínicas y corazón levemente desplazados a la izquierda, no se demostró adenopatías mediastínicas. Arterias bronquiales prominentes. Varias opacidades pulmonares en su mayoría poligonales y de base pleural, y algunas lineales, que no han variado con respecto a estudio previo, la opacidad de mayor tamaño corresponde a una imagen periférica de base pleural que mide 10 mm ubicada en el segmento lingular inferior (imagen 139) la cual no ha variado. Mínima cantidad de líquido en el espacio post neumonectomía basal izquierdo, no se observa derrame pleural.
Impresión diagnóstica: Sin evidencias de recidiva o diseminación de primario conocido.